Antecedentes clínicos:
Insuficiencia cardíaca congestiva. Se dispone estudio previo del 29-1-15 para comparar.

Hallazgos:
No se observan defectos de llene en el árbol pulmonar compatible con trombos. Aorta torácica es de trayecto tortuoso. La porción tubular de la aorta ascendente se mantiene estable respecto estudio previo con un diámetro de 50 x 53 mm a la altura de la bifurcación del tronco de la arteria pulmonar. Se observa prótesis valvular aortica normofuncionante, similar a estudio previo. La porción sinusal de la raíz aortica mide 40 x 41 x 42 mm y la unión sino-tubular mide 41 mm en sus diámetros mayores, sin cambios significativos. La aorta descendente mide hasta 30 mm de diámetro a la altura de la vena pulmonar inferior izquierda, similar a previo. Tronco de la arteria pulmonar de 29 mm de diámetro. Corazón aumentado de tamaño. Ateromatosis calcificada de vasos aórticos, supraaórticos y coronarios. No se observa derrame pleural. Pericardio fino. No se observan linfonodos mediastínicos aumentado de tamaño. Vía aérea principal permeable. No se observan imágenes sugerentes de condensación pulmonar ni nódulos pulmonares mayores de 5 mm de diámetro. Fractura costal de la 9ª a en 11ª costilla derecha. Suturas metálicas de esternotomía continuas. Nódulo tiroideo hipodenso de 17 mm de diametro en el lóbulo izquierdo, de similar tamaño que previo. Tejido mamario a izquierdo similar característica que previo.

Impresión:
La dilatación de la aorta tanto en su porción ascendente como descendente se encuentra de similar tamaño que en el estudio previo. Ateromatosis difusa aorto-coronaria y de vasos supraaórticos. Cardiomegalia. Fracturas costales derechas. Nódulo tiroideo izquierdo sin cambios.